TC de tórax
Descripción de hallazgos: Arbol tráqueo bronquial principal permeable. El árbol tráqueo bronquial se observa permeable. Las estructuras vasculares mediastínicas no presentan alteraciones salvo algunas placas ateromatosas calcificadas en el arco aórtico. No se observa linfonodos mediastínicos aumentados de tamaño. Cámaras cardíacas de tamaño normal. No se observa derrame pericárdico. Bandas atelectásicas en ambos lóbulos inferiores. Derrame pleural laminar bilateral. Calcificaciones en arterias coronarias.